Informe de TC de tórax

Hallazgos:
Árbol traqueo-bronquial principal permeable, con algunas imágenes que sugieran secreciones en el lumen traqueal distal. Pulmones sin imágenes de condensación. Menor volumen del lóbulo superior izquierdo asociado a bandas de aspecto cicatricial, atelectasias e imágenes nodulares y lineales calcificadas, de aspecto secuelar. Leve patrón de atenuación en mosaico, con algunas opacidades en vidrio esmerilado peribroncovasculares de predominio periférico en el lóbulo superior izquierdo. Nódulo pulmonar sólido de 6 mm en el segmento lateral del lóbulo medio (imagen 137). Otra imagen nodular subpleural de 7 mm en el segmento lingular (Imagen 136). Granulomas pulmonares calcificados bilaterales. Opacidades reticulares basales posteriores y atelectasias subsegmentarias de aspecto hipoventilatorio. Mínimo enfisema centrolobulillar y paraseptal. Imagen nodular polilobulada de 41 mm con densidad de partes blandas que impresiona de base pleural en el hemitórax superior izquierdo. No se observa derrame pleural. Pericardio fino. Corazón de tamaño normal. Grandes vasos mediastínicos de trayecto y calibre normales. Ateromatosis aórtica, coronaria y de troncos supraaórticos. Calcificaciones en el plano valvular aórtico. No se observa linfonodos mediastínicos aumentados de tamaño. Esqueleto torácico sin lesiones destructivas ni infiltrativas evidentes. Espondilosis dorsal multisegmentaria. Tiroides de tamaño normal con algunas imágenes nodulares hipodensas de hasta 6 mm.

Impresión:
Menor volumen pulmonar del lóbulo superior izquierdo asociado a bandas atelectásicas de imágenes calcificadas, posiblemente secuelares. Tenues opacidades en vidrio esmerilado peribroncovasculares bilaterales, puede tener un origen inflamatorio - infeccioso. Nódulos pulmonares bilaterales, indeterminados. Mínimo enfisema pulmonar. Imagen nodular polilobulada de base pleural, indeterminada. Puede corresponder un tumor fibroso pleural entre otras posibilidades. Ateromatosis aortocoronaria y de troncos supraaórticos. Calcificaciones del anillo valvular aórtico. Nódulos tiroideos.